Informe de TC de tórax

Hallazgos:
Árbol tráqueo-bronquial principal permeable. Aorta ascendente de lumen conservado, con engrosamiento parietal circunferencial difuso de hasta 5 mm, que realza con el medio de contraste y presenta leve aumento de atenuación del plano graso adyacente. Resto de grandes vasos mediastínicos de trayecto y calibre normal. Troncos supraaórticos permeables, sin cambio inflamatorio. Corazón de tamaño normal. Arterias coronarias permeables en su origen, sin cambios inflamatorios. Engrosamiento pericárdico, con leve derrame. Menor cantidad de derrame que en el estudio anterior. No se observan defectos de llene en el árbol arterial pulmonar compatibles con trombos. Nódulo retroesternal de 26 mm en el mediastino anterior izquierdo, de bordes regulares, bien definido, vascularizado. No se observan focos de condensación ni nódulos pulmonares sospechosos. Pequeña banda atelectásica basal izquierda. Superficie pleural sin alteraciones. No se identifican adenopatías mediastínicas. No se observan lesiones óseas torácicas traumáticas ni destructivas.

Impresión:
Hallazgos compatibles con aortitis ascendente. Signos de pericarditis con leve derrame, menor que en estudio previo. Nódulo solido mediastínico anterior. Considerar entre los diagnósticos diferenciales tiroides ectópico. Un timoma parece menos probable.